Tomografía computada de tórax
Descripción de hallazgos: Vía aérea principal permeable. Algunas imágenes de impactación mucosa de vía aérea periférica en lóbulos superiores. No se observan focos de condensación. Pequeños nódulos bilaterales menores de 3 mm, algunos de morfología poligonal, inespecíficos. Bandas atelectásicas bibasales, en língula y en lóbulo medio. Superficies pleurales sin alteraciones. No se observa derrame pericárdico. Corazón de tamaño conservado. Grandes vasos mediastínicos de calibre y trayecto conservados. Vasos coronarios y aorta con calcificaciones parietales. No se identifican adenopatías mediastínicas. Esqueleto torácico sin lesiones traumáticas ni agresivas evidentes. Ausencia parcial del 9º arco costal anterolateral izquierdo, posiblemente post quirúrgico.
Impresión: Escasas imágenes de impactación mucosa de vía aérea periférica. Ateromatosis aortocoronaria.